HALLAZGOS: Examen técnicamente adecuado, con buena opacificación de la arteria pulmonar y sus ramas. No se observan defectos de llene en el árbol arterial pulmonar compatibles con trombos. Leve dilatación del tronco de la arteria pulmonar, mide 31 mm de diámetro. Cámaras cardiacas de tamaño conservado, con relación VD/VI < 1. Ateromatosis mixta aórtica y de vasos supraaórticos, sin estenosis significativa. Leve derrame pericárdico. No se identifica derrame pleural significativo. Masa sólida hiliar derecha, de bordes espiculados, de aproximadamente 65 x 51 mm. Determina disminución de calibre de las arteria pulmonares al lóbulo inferior y medio, y obliteración de los bronquios al lóbulo medio con atelectasia secundaria del mismo. Múltiples nódulos sólidos pulmonares bilaterales de distribución aleatoria, incontables, el mayor de ellos a izquierda ubicado en el segmento basal posterior del lóbulo inferior mide 24 mm, y a derecha ubicado en el segmento posterior del lóbulo superior mide 42 mm. Resto del árbol traqueo-bronquial principal permeable. Engrosamiento parietal bronquial difuso. Esqueleto torácico sin rasgos de fractura ni lesiones óseas destructivas evidentes.
IMPRESIÓN DIAGNÓSTICA: Examen sin evidencias de tromboembolismo pulmonar. Masa hiliar derecha de aspecto neoplásico que determina atelectasia del lóbulo medio y disminución de calibre de las ramas lobares de la arteria pulmonar derecha, asociado a múltiples nódulos sólidos pulmonares compatibles con implantes secundarios. Leve dilatación del tronco de la arteria pulmonar. Leve derrame pericárdico. Ateromatosis aórtica y supraórtica.